Informe de TC de tórax

Hallazgos:
Tráquea y bronquios de calibre normal, permeables. Nódulos pulmonares de hasta 3 mm en lóbulo superior izquierdo (imágenes 109 y 86) y en lóbulo inferior izquierdo (imagen 220), sin variación de tamaño. No se han agregado nuevas lesiones nodulares pulmonares. No se observan focos de condensación. No se identifica derrame pleural. Pericardio sin alteraciones. Corazón de tamaño normal. Grandes vasos mediastínicos de calibre y trayecto normales. No se han agregado adenopatías en mediastino. Linfonodo hiliar derecho de 9 mm, sin cambios No se identifican lesiones óseas infiltrativas evidentes. Nódulos tiroideos derechos de 9 mm, sin cambios.

Impresión:
Pequeños nódulos pulmonares izquierdos, de naturaleza indeterminada, estables.